TOMOGRAFÍA COMPUTADA DE TÓRAX

HALLAZGOS:
Examen técnicamente adecuado, con buena opacificación de la arteria pulmonar y sus ramas. Extenso defecto de llenado central que se extiende desde la rama principal derecha de la arteria pulmonar a rama intermedia y arterias lobares superior, medio e inferior derechas con extensión a ramas subsegmentarias basales y oclusión de la arteria segmentaria basal lateral ipsilateral. Dilatación del ventrículo derecho, con relación VD/VI > 1,5. Tronco de la arteria pulmonar de 27 mm de diámetro. Resto de los grandes vasos mediastínicos sin alteraciones. Ateromatosis calcificada la aorta. No se observan linfonodos mediastínicos aumentados de tamaño. Vía aérea central permeable. Múltiples focos de condensación y vidrio esmerilado de predominio periférico y basal en todos los lóbulos pulmonares. No identifico nódulos sospechosos, derrame pleural ni neumotórax. Fracturas de los arcos posteriores de la 7ª a la 9ª costilla derechas. No identifico lesiones óseas de aspecto agresivo en esqueleto torácico.

IMPRESIÓN:
Tromboembolismo pulmonar agudo masivo con signos de sobrecarga de cavidades cardiacas derechas. Neumonía multifocal con patrón altamente sugerente de COVID-19.